Tomografía computada de tórax
Hallazgos: Con el examen se obtuvo una adecuada representación de las venas subclavias y yugulares internas que muestran permeabilidad adecuada, sin evidenciarse extravasación del medio de contraste. Vía venosa ingresando por yugular interna derecha con su extremo distal plegado, dirigido a craneal. Corazón y grandes vasos mediastino de calibre y trayecto normal. Derrame pleural de leve cuantía bilateral. Tráquea y bronquios principales permeables. Tráquea se le postero lateral derecho sin significado patológico. Extensa consolidación atelectásica, con tapones mucosos del lóbulo superior derecho. Finas atelectasias en las bases pulmonares. Extenso neumoperitoneo visible en el abdomen superior.
Impresión: No se demostró evidencia de lesión vascular. Vía venosa yugular derecha con extremo distal plegado en la vena yugular. Consolidación atelectásica del lóbulo superior derecho. Leve derrame pleural, atelectasias basales. Neumoperitoneo.